Tomografía computada de tórax

Hallazgos:
Árbol tráqueo-bronquial principal permeable. Grandes vasos mediastínicos de trayecto y calibre normal. Pulmones bien insuflados. Densidades lineales de aspecto residual en el segmento anterior del lobulo superior izquierdo. Dos pequeños nódulos en el lobulo superior izquierdo, de 5 y 3 mm de diámetro. Signos de fibrosis pulmonar focal en relación a osteofitos prominentes en cuerpos vertebrales dorsales. Pequeños quistes pulmonares aislados, con contenido aéreo. No se observa derrame pleural. No se observa linfonodos mediastínicos aumentados de tamaño. Placas ateromatosas calcificadas parietales en aorta. Corazón de tamaño normal.

Impresión diagnóstica:
Ateromatosis cálcica de la aorta. Nódulos pulmonares de naturaleza indeterminada. Pequeños quistes pulmonares sin significado patológico de importancia (acordes a la edad).